Tomografía computada de tórax

Descripción de hallazgos:
Árbol tráqueo-bronquial principal permeable. Pulmones adecuadamente insuflados. Los nódulos pulmonares preexistentes no muestran cambios.. Opacidad en vidrio esmerilado de 1 cm de diámetro en el segmento basal lateral del lóbulo inferior izquierdo, sin cambios. Han aparecido sendas opacidades focales reticulares y en vidrio esmerilado en los segmentos medial del lóbulo medio, basal medial del lóbulo inferior derecho y basal anteromedial del lobulo inferior izquierdo. Imágenes quísticas aisladas a derecha menores de 15 mm, sin cambios. No se observa derrame pleural. No se observa linfonodos mediastínicos aumentados de tamaño. Corazón de tamaño normal, sin derrame pericárdico. Grandes vasos mediastínicos de trayecto y calibre normal. Placas de ateroma calcificadas aórticas. Esófago dilatado y de pared difusamente engrosada. Hernia hiatal.

Impresión diagnóstica:
Opacidades reticulares y en vidrio esmerilado de aparición reciente, posiblemente en relación con proceso inflamatorio/infeccioso. Nódulos pulmonares bilaterales sin cambios con respecto a control previo. Hallazgos a nivel esofágico compatibles con cambios inflamatorios. Hernia hiatal por deslizamiento.